Hallazgos: Árbol traqueobronquial principal permeable. Engrosamiento bronquial difuso acentuado. Quiste enfisematoso de pared fina de 20 mm de diámetro mayor en el segmento anterior del lóbulo superior derecho. No se observa focos de condensación. Tampoco signos de enfermedad intersticial. No identifico nódulos sospechosos. Algunos nodulillos centrolobulillares escasos periféricos en los lóbulos inferiores, de aspecto inflamatorio. Tenue mosaico de perfusión difuso bilateral, que es compatible con atrapamiento aéreo adquisiciones en espiración. Vidrio esmerilado en el segmento medial del lóbulo medio, que impresiona secundario a atelectasia parcial de éste. Superficies pleurales y pericárdica sin alteraciones. Corazón de tamaño conservado. Grandes vasos mediastínicos de trayecto y calibre normales. El tronco de la arteria pulmonar mide 28 mm de diámetro. Ateromatosis aórtica. No se observa linfonodos mediastínicos aumentados de tamaño. Dilatación esofágica con contenido líquido y aire. Esqueleto torácico sin lesiones agresivas. Espondilosis dorsal.
Impresión diagnóstica: Signos de bronquiolitis constrictiva bilateral. Ateromatosis aórtica. Dilatación esofágica.